Tomografía computada de tórax

Descripción de hallazgos:
Arbol traqueo bronquial principal permeable. No se observan imágenes de condensación. Pequeño nódulo apical izquierdo de 2,5 mm Superficie pleural y pericardio sin alteraciones. Grandes vasos mediastínicos de trayecto y calibre conservado. El tronco de la arteria pulmonar mide 26 mm. La raíz de la aorta mide 35 mm, con presencia de ateromatosis cálcica en relación al cayado aórtico. No observo linfonodos mediastínicos aumentados de tamaño. Tiroides aumentada de tamaño en forma difusa, con presencia de un nódulo hipodenso de 6 mm en relación al lóbulo tiroideo derecho y otro nódulo de 11 mm con algunas calcificaciones en relación al lóbulo tiroideo izquierdo Presencia de esófago yeyuno anastomosis, amplia, sin signos de complicación en esta adquisición.

Impresión:
Pequeño nódulo apical izquierdo de aspecto indeterminado. Aumento de tamaño de glándula tiroides asociado a la presencia de nódulos bilaterales, algunos calcificados. De estimarse clínicamente necesario se puede caracterizar de mejor manera con estudio ecográfico.